Descripción de hallazgos:
Examen técnicamente adecuado, con buena opacificación de la arteria pulmonar y sus ramas. En relación a la arteria para el segmento pulmonar basal posterior derecho, se observa un defecto de llene endoluminal, compatible con un trombo. Resto del árbol arterial pulmonar sin defecto de llene compatibles con trombos. Tronco de la arteria pulmonar de 22 mm de diámetro. Cámaras cardiacas de tamaño conservado, con relación VD/VI < 1. Grandes vasos mediastínicos de calibre conservado, con algunas placas de ateromas parcialmente calcificadas parietales en el arco aortico y troncos supraaórticos. Linfonodos mediastínicos menores de 10 mm, algunos de ellos parcialmente calcificados. Superficies pleurales y pericardio sin alteraciones. Árbol traqueo-bronquial principal permeable. Pulmones adecuadamente insuflados, sin imágenes de condensación.. Algunos nódulos pulmonares calcificados, benignos. Esqueleto torácico sin lesiones traumáticas ni infiltrativas evidentes. Reservorio de quimioterapia en pared torácica anterosuperior izquierda con catéter con extremo distal en vena cava superior. Incidentalmente se observan múltiples lesiones hepáticas con el aspecto de implantes secundarios.

Impresión:
Tromboembolismo pulmonar de la arteria para el segmento basal posterior derecho, de aspecto reciente. Ateromatosis cálcica aórtica y de troncos supraaórticos. Lesiones hepáticas con el aspecto de implantes secundarios.